TC DE TÓRAX
DESCRIPCIÓN DE HALLAZGOS: Árbol traqueo-bronquial principal permeable. Atelectasia parcial del lóbulo inferior derecho y lóbulo medio y atelectasias en banda basales izquierdas. Nódulos pulmonares presentes en estudio previo, sin cambios, dos en el segmento basal lateral del LII (imagen 223) y otro en el segmento medial del LM (imagen 178). Corazón de tamaño conservado con algunas calcificaciones en arterias coronarias. Calcificaciones del anillo mitral El plano valvular aórtico. No se observa derrame pleural ni pericárdico. Vena cava superior de menor calibre de lo habitual, así como las venas yugulares internas, con presencia de colaterales venosas en la pared toracoabdominal anterior, de aspecto secuelar trombótico. Calcificaciones parietales en el arco aórtico, tronco braquiocefálico y escasas en aorta descendente. No se identifica adenopatías mediastínicas según criterio de tamaño. No se observa lesiones óseas traumáticas ni destructivas. Calcificación del ligamento longitudinal anterior a nivel de la columna dorsal, considerar DISH. Reservorio de catéter en hemitórax superior izquierdo con extremo insinuado en vena cava superior.
IMPRESIÓN: Atelectasia parcial del lóbulo inferior derecho y lóbulo medio. Pequeños nódulos pulmonares sin cambios. Ateromatosis aortocoronaria.